DESCRIPCIÓN DE HALLAZGOS: Árbol tráqueo-bronquial principal permeable. Grandes vasos mediastínicos de trayecto y calibre normal. Pulmones bien insuflados, sin sombras de condensación. Se observan nódulos pulmonares y subpleurales, de similares características a examen anterior, uno de ellos calcificado. No se observa derrame pleural. No se observa linfonodos mediastínicos aumentados de tamaño. Aorta con placas de ateroma parietales. Corazón de tamaño normal. Aumento de tamaño de la glandula tiroídea, con numerosas imágenes nodulares hipodensas en su espesor, algunas calcificadas a izquierda.
IMPRESIÓN: Nódulos pulmonares bilaterales, algunos de características benignas y otros indeterminada, sin cambios respecto a tomografía computada previa. Bocio multinodular.